Descripción de hallazgos:
Árbol tráqueo-bronquial principal permeable. Grandes vasos mediastínicos de trayecto y calibre normal. La aorta ascendente mide 26 mm, la descendente 24 mm. El tronco de a arteria pulmonar mide 23 mm. Pulmones bien insuflados, sin imágenes de condensación. A derecha se observan dos pequeños nódulos de 2 mm. Opacidad en banda en segmento lateral de lóbulo medio, compatible con banda atelectásica. Opacidad en banda a nivel del segmento basal posterior del lóbulo inferior derecho. Enfisema paraseptal apical derecho. Quiste pulmonar perivascular de 7 mm en segmento posterior de lóbulo inferior izquierdo. No se observa derrame pleural. No se observa linfonodos mediastínicos aumentados de tamaño. Corazón de tamaño normal. Pericardio sin alteraciones. Metástasis hepáticas.

Impresión:
Nódulos pulmonares derechos menores de 3 mm. Bandas atelectásicas bilaterales Enfisema pulmonar leve.